Tomografía computada de tórax

Descripción de hallazgos:
Árbol traqueo-bronquial principal permeable. No se observa foco de condensación. En segmento posterior basal de lóbulo inferior izquierdo se observa micronodulo de 3mm de diámetro (imagen 174). Superficies pleurales y pericardio sin alteraciones. Corazón de tamaño normal. Grandes vasos mediastínicos de calibre y trayecto conservados. No se observa linfonodos mediastínicos aumentados de tamaño. En el esqueleto torácico no se identifica lesiones traumáticas ni infiltrativas.

Impresión:
Pequeño nódulo basal izquierdo inespecífico.